Informe de TC de tórax
Hallazgos: Árbol traqueo-bronquial principal permeable. No se observa focos de condensación. Tenues opacidades en vidrio esmerilado subpleurales en la língula, inespecíficas. Signos de disminución de volumen del lóbulo medio, con engrosamiento septal liso y algunas bandas parenquimatosas subpleurales, que pudieran corresponder a cambios post actínicos. También hay algunas bandas parenquimatosas en el lóbulo superior derecho y en el segmento basal anteromedial del lóbulo inferior izquierdo. Opacidad nodular alargada de 11 mm en el segmento basal anterior de lóbulo inferior derecho, otros nódulos de 4 mm en el segmento anterior de lóbulo superior derecho (imagen 99), otro de 4 mm en segmento basal lateral del lóbulo inferior derecho (imagen 196), de 4 mm en la língula (imagen 150 y 200). Superficies pleurales y pericardio sin alteraciones. Corazón de tamaño normal. Grandes vasos mediastínicos de calibre normales. No se observa linfonodos mediastínicos aumentados de tamaño. Esqueleto torácico sin lesiones infiltrativas. Hernia hiatal por deslizamiento. Aumento difuso de tamaño de la glándula tiroides. Engrosamiento del plano cutáneo de la mama derecha, posiblemente cambios post tratamiento.
Impresión diagnóstica: Nódulos pulmonares bilaterales en las ubicaciones descritas, inespecíficos. Cambios de aspecto post actínico en el lóbulo medio. Pequeña hernia hiatal. Bocio.